Informe de TC de tórax
Descripción de hallazgos: Vía aérea principal permeable. Lobectomía media e inferior. Condensaciones con bronquiectasias en el LSD compatible con neumontis actinica, con discreto aumento de su extensión en el vértice y algunas opacidades centrolobulillares en el segmento anterior. Han desaparecido algunos focos y densidades centrolobulillares del segmento posterior de este lóbulo y del lóbulo inferior izquierdo y han aparecido nuevas opacidades nodulares en vidrio esmerilado en el segmento anterior del mismo lóbulo. Leve enfisema paraseptal sin cambios. Corazón de tamaño normal. No se observa derrame pericárdico. Calcificación de las arterias coronarias. Tronco pulmonar dilatado, mide 33 mm de diámetro. Aorta de trayecto y calibre normal, con algunas calcificaciones parietales. No se observan linfonodos mediastínicos aumentados de tamaño. Persisten linfonodos prominentes intercostales bajos derechos sin cambios de tamaño (8 mm). Persiste área osteoblástica del arco posterior de la 7ma costilla, sin cambios. Cambios degenerativos de la columna dorsal.
Impresión: Control Ca pulmonar, sin evidencias de recidiva local. Persisten cambios actínicos pulmonares, sin cambios significativos respecto estudio previo. Aparición de algunas densidades centrolobulillares que pueden corresponder a manifestación de bronquiolitis.